Informe de TC de tórax
Descripción de hallazgos: Se explora dirigidamente el territorio de la arteria pulmonar y ramas principales. No se identifican defectos defectos de llene endoluminales sugerentes de tromboembolismo. Arteria pulmonar de calibre normal, de 22 mm. Corazón de tamaño normal con relación VD / VI menor de 1. Sonda de marcapaso subclavio izquierdo, con electrodos ubicados en VD apical y aurícula derecha. Se identifica un tercer cable con extremo distal abandonado en VD. Aorta de calibre normal. Tronco vasculares supraaórticos calibres conservados. No se identifican adenopatías mediastínicas. Remanente de tejido tímico habitual para la edad. Tráquea y bronquios principales permeables. No se identifican imágenes de condensación pulmonar ni lesiones nodulares pulmonares sospechosas. Superficies pleurales y pericardio sin alteraciones No se identifican lesiones óseas traumáticas ni destructivas en el esqueleto torácico. Voluminosa lesión focal hepática en lóbulo hepático izquierdo, sin realce evidente con el uso de contraste en este protocolo de estudio.
Impresión diagnóstica: Examen sin evidencia de tromboembolismo pulmonar. Voluminosa lesión focal hepática, que puede ser mejor caracterizada con estudio trifásico o ecografía.